TC de tórax
Hallazgos: Vía aérea principal permeable. No se observa focos de condensación. Nódulo sólido de 3 mm en el segmento lateral del lóbulo medio (imagen 136). Bandas atelectásicas bibasales. Trazas de enfisema centroacinar. Grandes vasos mediastínicos permeables y de calibre normal. Corazón de tamaño normal, no se observa derrame pericárdico. No se observa adenopatías ni derrame pleural. Sin lesiones óseas de carácter agresivo. Posible secuela traumática del sexto arco costal izquierdo.
Impresión: Pequeño nódulo pulmonar del lóbulo medio, de naturaleza indeterminada.